Informe de TC de tórax
Antecedentes clínicos: Tumor cerebral temporal izquierdo, sospecha de metástasis, hipertensión, diabetes, cardiopatía coronaria, estudio de primario tumoral.
Hallazgos: Vía aérea principal permeable. No se observa focos de condensación. Nódulo de 7 mm en el segmento superior del lóbulo inferior derecho (imagen 124, serie 3). No se observa derrame pleural. Superficie pleural lisa. Grandes vasos mediastínicos permeables y de calibre normal. Placas de ateroma parietales parcialmente calcificadas aórticas. Corazón de tamaño conservado. Calcificaciones coronarias. No se observa derrame pericárdico. Linfonodos mediastínicos de tamaño normal. No se observa adenopatías axilares. Pequeña hernia hiatal por deslizamiento. Nódulo hipodenso tiroideo derecho de 10 mm y calcificado izquierdo de 7 mm. Pequeñas calcificaciones en la mama izquierda. Esqueleto torácico sin lesiones infiltrativas.
Impresión: Pequeño nódulo del lóbulo inferior derecho de naturaleza indeterminada. Nódulos tiroideos. Ateromatosis aortocoronaria. Pequeña hernia hiatal.